Informe de TC de tórax

Descripción de hallazgos:
Tubo endotraqueal con extremo distal insinuado en el bronquio principal derecho. Bronquio fuente derecho ocupado por secreciones y escasa representación de los bronquios segmentarios del lóbulo inferior derecho. Extensos focos de condensación, relleno alveolar y vidrio esmerilado difuso bilateral, de leve predominio en el lóbulo inferior derecho y ambos lóbulos superiores. No se identifica derrame pleural significativo. Corazón posiblemente aumentado de tamaño a expensas del VI. Leve a moderado derrame pericárdico, con un espesor máximo de 13 mm. Grandes vasos mediastínicos de trayecto y calibre normales. Múltiples adenopatías bilaterales cervicales bajas, axilares y retropectorales de hasta 14 mm. En mediastino en este estudio no contrastado se logra identificar algunas adenopatías paratraqueales derechas y paraaórticas de hasta 11 mm. Esqueleto torácico sin lesiones infiltrativas. Fractura reciente del tercio medio del cuerpo esternal, no desplazada.

Impresión:
Intubación monobronquial derecha. Extensos focos de condensación y relleno alveolar pulmonar bilateral. En caso de instalación aguda del cuadro actual considerar dentro de las posibilidades hemorragia alveolar y/o etiología inflamatoria infecciosa. Leve a moderado derrame pericárdico. Múltiples adenopatías cervicales bajas, retroperitoneales, axilares y algunas mediastínicas. Fractura esternal reciente.